Tomografía computada de tórax
Hallazgos: Árbol traqueobronquial principal permeable. No se observa focos de condensación. Nódulo sólido de 3 mm en el segmento superior del lóbulo inferior izquierdo, sin cambios respecto de estudio previo (imagen 99, serie 1). No han aparecido nuevos nódulos. Superficies pleurales y pericardio sin alteraciones. Corazón de tamaño normal. Grandes vasos mediastínicos de trayecto y calibre normales. No se observa linfonodos mediastínicos aumentados de tamaño. Esqueleto torácico sin lesiones traumáticas ni destructivas evidentes.
Impresión diagnóstica: Pequeño nódulo en el lóbulo inferior izquierdo, sin cambios respecto de estudio previo.